TC de tórax
Hallazgos: Árbol tráqueo bronquial principal permeable, con abundantes secreciones inundando el bronquio intermedio derecho y sus ramas. Tubo endotraqueal insinuado en el origen del bronquio fuente izquierdo. Persiste el defecto parietal anterior traqueal infratiroideo posiblemente en contexto de traqueostomía previa. Leve disminución del tamaño del foco de condensación del lóbulo inferior derecho, con reabsoción parcial del aire bronquial y leve derrame pleural ipsilateral sin cambios significativos. Disminución de las áreas en vidrio esmerilado y relleno alveolar en la porción más inferior del lóbulo superior derecho y lóbulo medio, con resolución casi completa de éstas, en los segmentos basal anteromedial izquierdo e inferior lingular. Persiste condensación-atelectásica del segmento basal posterior izquierdo. Se ha resuelto el derrame pleural a izquierda. Aumento del número de los linfonodos mediastínicos, todos ellos menores de 10 mm, sin cambios. Grandes vasos mediastínicos de calibre normal. Ateromatosis cálcica aórtica y de troncos supra aórticos. Cateter venoso central subclávio derecho con extremo distal em aurícula derecha. Corazón de tamaño normal. Sonda transcurriendo por esófago, con extremo distal en cuerpo gástrico. Cambios postquirúrgicos de columna cervical con artrodesis con tornillos y barras de fijación, sin diferencias significativas con respecto a estudio previo.
Impresión diagnóstica: Control de condensación basal derecha, asociado a áreas de vidrio esmerilado y relleno alveolar bilateral, de leve menor cuantía que en examen previo. Leve derrame pleural derecho. Resto del examen no presenta cambios significativos para consignar.